TC DE TÓRAX

HALLAZGOS:
Árbol traqueo-bronquial principal permeable. No se observa focos de condensación ni nódulos de carácter sospechoso. Superficies pleurales y pericardio sin alteraciones. Corazón de tamaño aumentado. Grandes vasos mediastínicos de calibre y trayecto normales. Placas de ateroma hipodensas en aorta descendente. Pequeña hernia hiatal por deslizamiento. No se observa linfonodos mediastínicos aumentados de tamaño. Esqueleto torácico sin lesiones traumáticas ni infiltrativas evidentes. Cambios degenerativos en la columna dorsal.

IMPRESIÓN DIAGNÓSTICA:
Ateromatosis aórtica. Pequeña hernia hiatal.